HALLAZGOS: Examen técnicamente adecuado, con buena opacificación de la arteria pulmonar y sus ramas. No se observan defectos de llene en el árbol arterial pulmonar compatibles con trombos. Tronco de la arteria pulmonar de 26 mm de diámetro. Cámaras cardiacas de tamaño conservado, con relación VD/VI < 1. Grandes vasos mediastínicos de calibre conservado. Adenopatía hiliar y paratraqueal inferior derechas de hasta 12 mm, inespecíficas. No se observa derrame pleural ni pericárdico. Vía aérea principal permeable, con discreto engrosamiento bronquial difuso. Atelectasias subsegmentarias bibasales. Escasas opacidades centrolobulillares subpleurales en el segmento lingular lateral y basal posterior izquierdo, que impresionan en contexto inflamatorio - infeccioso de la vía aérea pequeña. No se identifican focos de condensación ni nódulos pulmonares mayores de 5 mm. Cambios degenerativos intervertebrales multisegmentarios de la columna dorsal.
IMPRESIÓN: Sin evidencias de tromboembolismo pulmonar. Escasas opacidades centrolobulillares subpleurales bilaterales, posiblemente en contexto inflamatorio - infeccioso de la vía aérea pequeña. Adenopatías mediastínicas derechas, inespecíficas.